HALLAZGOS:
Examen técnicamente adecuado, con buena opacificación de la arteria pulmonar y sus ramas. No se observan defectos de llene en el árbol arterial pulmonar compatibles con trombos. Tronco de la arteria pulmonar de 28 mm de diámetro. Cámaras cardiacas de tamaño conservado, con relación VD/VI < 1. Grandes vasos mediastínicos sin alteraciones. No se observan linfonodos mediastínicos aumentados de tamaño. Tubo endotraqueal con extremo a 7 cm de la carina. Atelectasia del segmento basal posterior derecho y de los segmentos basales y superior del lóbulo inferior izquierdo. Derrame pleural bilateral, leve a derecha y moderado a izquierda. Pericardio sin alteraciones. Esqueleto torácico sin lesiones destructivas. Hemangioma del cuerpo vertebral de T12. Catéter venoso central yugular derecho con extremo distal insinuado en aurícula derecha. Sonda enteral con extremo distal infradiafragmático.

IMPRESIÓN DIAGNÓSTICA:
Examen sin evidencias de tromboembolismo pulmonar. Atelectasias multisegmentarias bibasales. Derrame pleural bilateral, de leve cuantía a derecha y moderada cuantía a izquierda.